TC DE TÓRAX
DESCRIPCIÓN DE HALLAZGOS: Árbol tráqueo-bronquial principal permeable. No se observa nódulos sospechosos. Progresión del compromiso intersticial pulmonar difuso, con aumento en cuantía y densidad del retículo subpleural bilateral y de las bronquiectasias y bronquiolectasias por tracción asociadas, más marcado en el lóbulo medio, língula y en los segmentos basales mediales anteriores de los lóbulos inferiores, sin un claro gradiente apicobasal ni aparición de panal. Superficies pleurales y pericardio sin alteraciones. No se observa derrame pleural. Corazón de tamaño normal. Calcificaciones coronarias. No se observa derrame pericárdico. Grandes vasos mediastínicos de trayecto y calibre normales. Leve ateromatosis cálcica aórtica y de vasos supraaórticos. No se observa linfonodos mediastínicos aumentados de tamaño. No se identifican lesiones de carácter agresivo en el esqueleto torácico. Han aparecido fracturas con signos de consolidación en evolución en los arcos anteriores de la tercera a la séptima costillas derechas y cuarto y quinto arcos anteriores izquierdos, sin desplazamiento significativo de los segmentos óseos. Hernia hiatal por deslizamiento, con fondo gástrico ascendido al tórax.
IMPRESIÓN DIAGNÓSTICA: Progresión del compromiso intersticial pulmonar difuso fibrosante, con patrón de probable UIP. Fracturas costales bilaterales, con signos de consolidación en evolución. Resto del estudio sin cambios significativos.